TC de tórax

Hallazgos:
Árbol traqueo-bronquial principal permeable. No se observa focos de condensación. Ha aumentado el compromiso intersticial con engrosamiento septal inter e intralobulillar bilateral, de distribución periférica y peribroncovascular, especialmente hacia el lóbulo superior derecho y peribroncovascular de los lóbulos inferiores, sin gradiente craneocaudal, asociado a bronquiolectasias por tracción y áreas parcheadas de vidrio esmerilado. No se observa panalización. En estas condiciones, no se observan nódulos mayores a 4 mm. Corazón de tamaño normal. Pericardio sin alteraciones. Grandes vasos mediastínicos de trayecto y calibre normales. Adenopatías mediastínicas de mayor tamaño, paratraqueales superiores derechas e inferiores bilaterales, subaórticas, prevasculares y subcarinales de hasta 14 mm en su eje menor. Han aparecido adenopatías hiliares derechas de hasta 16 mm. Esqueleto torácico sin lesiones traumáticas ni infiltrativas evidentes Reservorio subcutáneo pectoral derecho con catéter con extremo distal en vena cava superior.

Impresión:
Enfermedad intersticial difusa con patrón inconsistente con UIP, con progresión significativa respecto a estudio previo. Adenopatías mediastínicas de mayor tamaño. Aparición de adenopatías hiliares.